INFORME DE TC DE TÓRAX

HALLAZGOS:
Árbol traqueobronquial principal permeable. No se observan focos de condensación ni nódulos sospechosos. Pequeños nódulos calcificados en el segmento apical del lóbulo superior derecho y basal posterior de ambos lóbulos inferiores, sin significado patológico. Superficies pleurales sin alteraciones. Corazón de tamaño normal. Leve derrame pericárdico. Grandes vasos mediastínicos de trayecto y calibre normales. Ateromatosis cálcica marginal del arco aórtico. No se observan adenopatías mediastínicas, hiliares ni axilares. Tampoco se identifica lesiones óseas traumáticas ni infiltrativas evidentes en el esqueleto torácico.

IMPRESIÓN:
Estudio sin evidencia diseminación intratorácica del primario conocido. Leve derrame pericárdico. Ateromatosis aórtica.